TC de tórax

Hallazgos:
Contenido endoluminal en bronquios fuentes, segmentarios y subsegmentarios bibasales. Engrosamiento de las paredes bronquiales. Tubo traqueal con extremo distal a 8 mm de la carina. Focos de condensación que comprometen gran parte de lóbulos inferiores y, en menor medida, LM y língula. Se asocian a nódulos centrolobulillares que tienen a confluir que comprometen todos los lóbulos pulmonares. Atelectasia parcial del LII. Moderado derrame pleural derecho. Corazón de tamaño normal. Calcificaciones coronarias. Pericardio fino. Adenopatías paratraqueales inferiores de hasta 12 mm y subcarinal de 13 mm. Grandes vasos mediastínicos de trayecto y calibre normal. Pequeñas placas de ateroma calcificadas en el arco aórtico. Pequeñas estructuras vasculares tortuosas periesofágicas distales, sugerentes de várices. No se observa lesiones óseas de aspecto agresivo. En porciones visibles del abdomen se observa cirrosis hepática asociada a signos de hipertensión portal conocidos y leve ascitis, de menor cuantía.

Impresión:
Concordante con extensa neumonía aspirativa. Atelectasia parcial del lóbulo inferior izquierdo. Moderado derrame pleural derecho. Adenopatías mediastínicas, posiblemente reactivas. Ateromatosis aortocoronaria. Tubo traqueal con extremo distal bajo.